Tomografía computada de tórax

Hallazgos:
Ascenso del hemidiafragma derecho. Tráquea y bronquios principales permeables. Vasos mediastínicos de trayecto y calibre normal. Calcificaciones parietales aórticas marginales. No se observa imágenes de condensación ni nódulos de aspecto sospechoso. Banda atelectásicas basales derechas y en la língula. Pequeño quiste aéreo basal izquierdo de 12 mm, inespecífico. No se observa derrame pleural. Algunos linfonodos mediastínicos de hasta 10 mm, tenuemente calcificados. Corazón de tamaño normal. No se observa derrame pericárdico. Esqueleto torácico sin lesiones traumáticas ni destructivas. Espondilosis dorsal y disminución de altura de cuerpos vertebrales en contexto de cambios degenerativos. Pequeña hernia hiatal por deslizamiento.

Impresión diagnóstica:
Examen sin evidencia de diseminación secundaria. Ateromatosis aortica.